TC de tórax
Hallazgos: Vía aérea principal permeable. No se observa focos de condensación. No se observa derrame pleural. Grandes vasos mediastínicos de calibre normal. Corazón de tamaño normal. Linfonodos paratraqueales superiores de hasta 10 mm. Linfonodos supraclaviculares y axilares izquierdos de hasta 22 mm. Aumento difuso de tamaño de la glándula tiroides. Pequeña hernia diafragmática posterior derecha, con contenido adiposo.
Impresión diagnóstica: Linfonodos mediastínicos superiores, supraclaviculares y axilares izquierdos, levemente aumentados de tamaño. Bocio difuso.